TC DE TÓRAX

HALLAZGOS:
Árbol tráqueo-bronquial principal permeable. Fractura de un cartilago traqueal a unos 5 cm de la glotis, lo que provoca discreta disminución del calibre a 1,6 cm en el diámetro transverso. Bronquiectasias cilíndricas en ambos lóbulos inferiores y en el segmento anterior del lóbulo superior derecho. Fina imagen lineal de aspecto residual en el lóbulo superior derecho. No se observa foco de condensación. Las estructuras vasculares mediastínicas no presentan alteraciones, salvo algunas placas calcificadas en las paredes aórticas. Cámaras cardíacas de tamaño normal. Calcificaciones en arterias coronarias. Calcificaciones en el plano de la válvula aórtica. No se observa derrame pericárdico. Hernia hiatal.